Tomografía computada de tórax

Descripción de hallazgos:
En la región cervical antero - inferior e insinuándose al opérculo torácico existe aumento de la densidad del tejido adiposo y algunas burbujas de gas paratraqueales, en el contexto post quirúrgico reciente, no se reconocen colecciones en este estudio no contrastado. Numerosos linfonodos mediastínicos en compartimientos subaórtico y paratraqueal, inferiores a 10 mm y un ganglio de 10 mm en el hilio pulmonar izquierdo. Aorta, tronco de arteria pulmonar de calibre normal. Bazo de tamaño normal. No hay derrame ni engrosamiento del pericardio. No hay derrame pleural. Traquea, vía aérea central permeables. Pulmones adecuadamente insuflados, opacidad periférica mal delimitada, de forma irregular en el segmento lateral del lóbulo medio, probablemente inflamatoria. Atelectasia pasiva basal posterior de ambos lóbulos inferiores. Aumento difuso de la densidad ósea en el contexto de alteración del metabolismo ya conocido.

Impresión diagnóstica:
Adenopatías mediastínicas y en hilio pulmonar izquierdo. Opacidad del lóbulo medio de aspecto inflamatorio. Alteración difusa ósea. Cambios post quirúrgicos en región cervical antero - inferior y opérculo torácico.